Tomografía computada de tórax
Descripción de hallazgos: Tráquea y bronquios principales permeables. Condensación atelectásica del lóbulo inferior izquierdo y del segmento lingular inferior. Bandas atelectásica del segmento medial del lóbulo medio. No se identifican otros focos de condensación. Nodulo de 3 mm apical derecho. Derrame pleural moderado a izquierda y laminar a derecha. Corazón de tamaño normal. Leve derrame pericárdico. Ateromatosis coronaria izquierda. Ateromatosis aórtica. Signos de mastectomía radical izquierda. No se identifican adenopatías mediastínicas ni axilares. Incidentalmente se aprecia un nódulo heterogéneo con algunas calcificaciones gruesas en el lóbulo tiroideo izquierdo, el cual mide hasta 32 mm.
Impresión: Condensación atelectásica del lóbulo inferior izquierdo y del segmento lingular inferior. Derrame pleural moderado a izquierda y leve a derecha. Derrame pericárdico leve. Ateromatosis aorto - coronaria.